Tomografía computada de tórax

Hallazgos:
Artefacto de movimiento hacia las bases pulmonares, que limita parcialmente el estudio. En este contexto no se identifican defectos de llene en el árbol arterial pulmonar sugerentes de tromboembolismo. Corazón de tamaño normal. Relación VD / VI menor de 1. Tronco de la arteria pulmonar de calibre normal, mide 25 mm. Aorta torácica de calibre y trayecto conservado. Árbol traqueobronquial principal permeable. No identifico focos de condensación ni nódulos mayores de 6 mm. Superficies pleurales y pericardio sin alteraciones. Esqueleto torácico sin lesiones agresivas evidentes.

Impresión:
Estudio limitado parcialmente, sin evidencia de tromboembolismo pulmonar.